TC DE TÓRAX

HALLAZGOS:
Árbol traqueo-bronquial principal permeable. Escasos fenómenos de impactación mucosa de la vía aérea periférica en el LM. Pulmones sin imágenes de condensación ni nódulos mayores de 4 mm. Pequeños nódulos pulmonares derechos de hasta 3 mm, uno de ellos subsólido (imagen 89), sin cambios. Mínimo enfisemas paraseptal y centrolobulillar en los lóbulos superiores. Pequeñas densidades micronodulares periféricas centrolobulillares mal definidas en los lóbulos superiores, posiblemente en relación con hábito tabáquico. Superficies pleurales y pericardio sin alteraciones. Corazón de tamaño normal. Calcificaciones coronarias. Grandes vasos mediastínicos de trayecto y calibre normales. Placas de ateroma calcificadas aórticas. No se observa linfonodos mediastínicos aumentados de tamaño. Esqueleto torácico sin lesiones traumáticas ni infiltrativas evidentes. En segmentos visibles de abdomen se observa una imagen hipodensa en del segmento hepático II de 8 mm, y otras de similares características de pequeñas, sin cambios respecto a examen previo, posiblemente quistes. Pequeñas hernias diafragmáticas posteriores con contenido adiposo.

IMPRESIÓN:
Examen sin cambios significativos respecto a estudio previo.